HALLAZGOS: Árbol traqueo-bronquial principal permeable. Pulmones sin imágenes de condensación ni nódulos sospechosos. Atelectasia subsegmentaria medial del lóbulo medio. Superficies pleurales y pericardio sin alteraciones. Corazón de tamaño normal. Grandes vasos mediastínicos de trayecto y calibre normales. Adenopatías en cadena mamaria interna izquierda, retrocurales derechas y paracardíacas derechas de hasta 16 mm de diámetro. Esqueleto torácico sin lesiones traumáticas ni infiltrativas evidentes.
IMPRESIÓN: Adenopatías mediastínicas derechas y en cadena mamaria interna izquierda, inespecíficas.